DESCRIPCIÓN DE HALLAZGOS: Árbol traqueo bronquial principal permeable. Foco de condensación en el segmento ápico - posterior del lóbulo superior izquierdo, con un halo en vidrio esmerilado y opacidades nodulares y en árbol en brote adyacente a la condensación. Otras opacidades nodulares, mal definidas, con aspecto de condensación lobulillar ubicadas en el segmento superior y basal posterior del lóbulo inferior izquierdo. Foco de condensación y opacidades nodulares con árbol en brote, de similar características a las descritas anteriormente, ubicadas en el segmento basal posterior del lóbulo inferior derecho. No se observan nódulos de aspecto sospechoso. No se observa derrame pleural ni pericárdico. Corazón de tamaño normal. Grandes vasos mediastínicos de calibre conservado. No se identifican linfonodos mediastínicos aumentados de tamaño. Esqueleto óseo sin alteraciones relevantes.
IMPRESIÓN DIAGNÓSTICA: Hallazgos compatibles con neumonia multifocal. Las densidades en arbol en brote sugieren diseminación broncogéna. Considerar TBC en el diagnóstico diferencial.